TC de tórax
Descripción de hallazgos: Vía aérea central permeable. Leve engrosamiento de las paredes bronquiales con algunas impactaciones mucosas subsegmentarias. Focos parcheados de densidad en vidrio esmerilado periféricos que comprometen todos los lóbulos pulmonares, algunos con morfología perilobulillar. No identifico focos de condensación ni nódulos pulmonares sospechosos. Engrosamientos pleuroparenquimatosos biapicales. No se observa derrame pleural ni neumotórax. Corazón de tamaño normal, sin derrame pericárdico. Grandes vasos mediastínicos de trayecto y calibre normales. Placas de ateroma cálcicas aórticas y en tronco braquiocefálico derecho. Adenopatía subcarinal de 12 mm. Linfonodo periesofágico prominente de 6 mm. Pequeña hernia hiatal. No se observa lesiones óseas de aspecto agresivo. Cambios degenerativos de la columna dorsal. En porciones visibles del abdomen destacan cambios postquirúrgicos renales derechos. Quistes renales izquierdos de 26 mm, de similar tamaño. Divertículos de colon no complicados.
Impresión: Neumonía multifocal en resolución con patrón altamente sugerente de COVID-19. Pequeña adenopatía subcarinal, de aspecto reactivo. Ateromatosis aórtica y de troncos supraaórticos. Pequeña hernia hiatal.